Informe de TC de tórax

Hallazgos:
Árbol tráqueo-bronquial principal permeable. Grandes vasos mediastínicos de trayecto y calibre normal. Pulmones bien insuflados, sin focos de condensación ni nódulos. No se observa derrame pleural. No se observa linfonodos mediastínicos aumentados de tamaño. Corazón de tamaño normal. Remanente tímico en mediastino anterior levemente aumentado de tamaño. Catéter de quimioterapia con su extremo distal en vena cava superior.

Impresión:
Examen sin signos de diseminación intratorácica.